TOMOGRAFÍA COMPUTADA DE TÓRAX

HALLAZGOS:
Tráquea permeable. Opacidades en vidrio esmerilado multifocales bilaterales asociadas a engrosamiento del intersticio axial, predominantemente a nivel central, lo que disminuye el calibre de los bronquios principales y segmentarios. Múltiples nódulos de distribución al azar bilaterales de hasta 20 mm. Engrosamiento septal bilateral. Moderado derrame pleural bilateral. Grandes vasos mediastínicos de trayecto y calibre normales. No se observa linfonodos mediastínicos aumentados de tamaño. Corazón de tamaño normal con líquido laminar en el pericardio. En el tejido subcutáneo de la región preesternal se identifica un nódulo sólido de 33 mm y otros más pequeños adyacentes de similares características. Lesiones osteoblásticas en el esternón y los cuerpos vertebrales dorsales, T7, T9 y T10. Trombo en el interior de la vena subclavia izquierda con dilatación y colaterales superficiales

IMPRESIÓN DIAGNÓSTICA:
Los hallazgos descritos son compatibles con compromiso metastásico pulmonar y linfangitis carcinomatosa. Lesiones osteoblásticas esternales y vertebrales dorsales. Masa de partes blandas pre-esternal. Trombosis de vena subclavia izquierda Derrame pleural bilateral moderado.